Tomografía computada de tórax
Descripción de hallazgos: Examen con adecuada opacificación del tronco de la arteria pulmonar y sus ramas, sin identificarse defectos de llene compatibles con trombos. Focos de vidrio esmerilado bilaterales, la mayoría de morfología redondeada, que comprometen todos los lóbulos pulmonares, con discreto predominio en los lóbulos inferiores y distribución peribroncovascular y periférica. Bandas atelectásicas en los que lóbulos inferiores. No se observa derrame pleural ni neumotórax. Grandes vasos mediastínicos de calibre normal, permeables. Ateromatosis aórtica. Corazón de tamaño normal. No se observa derrame pericárdico. No se identifican adenopatías. No se observan lesiones óseas de aspecto agresivo. Cambios degenerativos de la columna dorsolumbar. Hígado de contorno nodular, con hipertrofia de los segmentos laterales y del caudado. Aumento de densidad e imágenes nodulares en el omento mayor. Lesión nodular mal delimitada tenuemente hipodensa en la cola del páncreas de 30 mm. Se sugiere considerar evaluación con tomografía computada abdomen con medio de contraste para mejor caracterización.
Impresión: Examen sin evidencia de tromboembolismo pulmonar. Neumonía multifocal, con patrón altamente sugerente de COVID-19.